TC de tórax

Descripción de hallazgos:
Tráquea y bronquios principales permeables. Engrosamiento parietal de bronquios principales segmentarias y bronquiolos asociados a patrón “árbol en brote”, más confluente en el segmento medial del lóbulo medio. Bronquiectasias del segmento medial del lóbulo medio y de la língula inferior. Múltiples nódulos sólidos, sin predominio superoinferior, con localización peribroncovascular. Algunos se asocian a opacidad en vidrio esmerilado perinodular. No se identifica derrame pleural ni pericárdico. Corazón aumentado de tamaño. Reemplazo valvular aórtico metálico. Tronco de la arteria pulmonar de calibre conservado. Aorta ascendente aumentada de calibre, mide hasta 47 mm de diámetro. Ateromatosis calcificada aórtica, coronaria y de los vasos supraaórticos. Linfonodos mediastínicos prominentes, por ejemplo, linfonodo subaórtico de 9 mm de diámetro en eje corto. En el cuerpo vertebral de D7 se observa una línea esclerótica transversal, sugerente de fractura antigua. Cambios degenerativos dorsales y cervicales inferiores.

Impresión:
Signos tomográficos de bronquiolitis infecciosa, con nódulos con patrón en árbol en brote, con signos atípicos para COVID 19. Múltiples nódulos sólidos, algunos asociados a densidad en vidrio esmerilado, peribroncovasculares. Considerar origen inflamatorio - infeccioso versus implantes secundarios en el diagnóstico diferencial. Imprescindible controlar. Cardiomegalia. Dilatación aórtica ascendente. Ateromatosis aortocoronaria.